Tomografía computada de tórax

Hallazgos:
Árbol tráqueo-bronquial principal permeable. Clips quirúrgicos en mediastino y en relación al bronquio principal derecho. Pulmón izquierdo disminuido de volumen con extenso compromiso intersticial, caracterizado principalmente por la presencia áreas de retículo, panalización, de predominio en los dos tercios inferiores. Opacidad focal plana de base pleural en el segmento ápico posterior del lóbulo superior izquierdo. Pulmón derecho hiperinsuflado en forma compensatoria. Imágenes lineales en el segmento anterior del lobulo superior derecho, lóbulo medio y lobulo inferior que pueden corresponder a lesiones cicatriciales o atelectasias subsegmentarias. Bronquiectasias cilindricas en lobulo medio y lobulo inferior derecho. El estudio en espiración muestra áreas de atrapamiento aéreo. No se observa derrame pleural ni neumotórax. El mediastino y el corazón desplazados hacia la izquierda, este último de tamaño normal. Linfonodos mediastínicos, para traqueales y para aórticos de hasta 12mm. Aorta con calcificaciones parietales. Pequeña hernia diafragmática posterior izquierda que contiene tejido adiposo.

Impresión:
Control de transplante pulmonar. Bronquiectasias cilindricas y zonas de atrapamiento aéreo en el pulmon transplantado. Signos de fibrosis en pulmón izquierdo. Opacidad de base pleural en el segmento ápico posterior izquierdo, posiblemente secuelar (comparar con examenes anteriores).